Tomografía computada de tórax

Hallazgos:
Vía aérea principal permeable. Ha disminuido de tamaño la imagen nodular dependiente de la pared anterior del bronquio fuente derecho. Secreciones traqueales. Ha disminuido significativamente de tamaño el foco de condensación del lóbulo inferior izquierdo, actualmente se observa algunas áreas de condensación nodulares peribroncovasculares y principalmente en vidrio esmerilado. También han disminuido de tamaño las imágenes nodulares del segmento superior del mismo lóbulo. Menor tamaño de la banda parenquimatosa del segmento basal anterior del lóbulo inferior derecho. No se observa derrame pleural. Catéter central periférico derecho con extremo distal en vena cava superior. Mínimo derrame pericárdico. El resto del estudio sin variaciones significativas que consignar.